DESCRIPCIÓN DE HALLAZGOS: Árbol traqueo-bronquial principal permeable. Opacidades lineales de aspecto cicatricial en ambos ápices pulmonares, sin cambios. Cambios cicatriciales postquirúrgicos en lóbulo superior derecho. Nódulos pulmonares bilaterales conocidos, sin cambios significativos. No han aparecido nuevos nódulos. No se observan focos de condensación. Leve enfisema paraseptal y centrolobulillar, de predominio superior y algo mayor a izquierda. Persisten tenues opacidades de aspecto reticular intralobulillar, de predominio en los segmentos postero basales, de menor cuantía que en estudio previo. Superficiales pleurales y pericardio sin alteraciones. Corazón de tamaño normal. Grandes vasos mediastínicos de trayecto y calibre normal. Placas de ateroma calcificadas aórticas y de vasos supraaórticos. Adenopatía de 12 mm. En el espacio supraaórticos, por delante del tronco venoso izquierdo (imagen 46), que en el estudio previo correspondía a un linfonodo de tamaño normal (4 mm). Linfonodos supraclaviculares izquierdos de hasta 9,5 mm. , al igual que otros linfonodos mediastínicos aumentados de tamaño, en el grupo prevascular y paraórticos , que en el estudio previo era de tamaño normal. Esqueleto torácico sin lesiones destructivas.
IMPRESIÓN: Adenopatías mediastínicas altas sugerentes de implantes, que no eran evidentes en estudio previo. Nódulos pulmonares bilaterales estables. Leve enfisema pulmonar, asociado a discreta enfermedad intersticial pulmonar, sin cambios significativos. Ateromatosis cálcica aórtica.